Informe de TC de tórax

Descripción de hallazgos:
Vía aérea principal permeable. Remisión casi completa del patrón de tipo micronodular de distribución perilinfática descrito en examen previo. No se observan signos de signos de fibrosis. Enfisema paraseptal de predominio en lóbulos superiores. Corazón de tamaño normal. Pericardio sin alteraciones. Calcificación de arterias coronarias. Stent en la arteria coronaria descendente anterior. Superficies pleurales sin alteraciones. Importante disminución del tamaño de las adenopatías mediastínicas, midiendo actualmente la mayor 10 mm. en ubicación subcarinal. Grandes vasos mediastínicos de calibre y trayecto conservados. Aorta ascendente levemente dilatada mide 43 mm. y la descendente 28 mm, con algunas placas ateromatosas calcificadas en su pared. El tronco de la arteria pulmonar mide 25 mm. Se observan 4 imágenes cálcicas redondeadas en la vesícula biliar. Esqueleto torácico sin alteraciones.

Impresión:
Control de sarcoidosis con marcada disminución del compromiso mediastínico y pulmonar en comparación a examen previo. Enfisema pulmonar. Leve dilatación de aorta ascendente. Colelitiasis.